INFORME DE TC DE TÓRAX

DESCRIPCIÓN DE HALLAZGOS:
Tráquea y bronquios principales permeables. Ocupación parcial del bronquio para segmento medial del LM por contenido endoluminal sugerente de secreciones, con impactación mucosa en sus porciones distales y atelectasias segmentaria medial. Se asocian algunas opacidades centrolobulillares mal definidas tanto en el lóbulo medio como en el segmento posterior del lóbulo superior derecho similares a estudio previo. Persistencia de las opacidades en vidrio esmerilado mal definidas y periféricas en LM y LSD, las cuales mantienen similar extensión y distribución. No se observa nódulos pulmonares sospechosos. Atelectasia subsegmentaria lingular. Pleura y pericardio normales. Corazón de tamaño normal. Grandes vasos mediastínicos de calibre y trayecto conservado. El tronco de la arteria pulmonar mide 28 mmde diámetro. No se observa linfonodos mediastínicos aumentaos de tamaño. Algunos linfonodos paratraqueales calcificados. Esqueleto torácico sin lesiones infiltrativas ni traumáticas evidentes.

IMPRESIÓN DIAGNÓSTICA:
Signos inflamatorios de la vía aérea pequeña de lóbulo superior derecho y lóbulo medio.